Hallazgos:
Árbol tráqueo-bronquial principal permeable. No se observan focos de condensación. Persiste el nódulo sólido en el segmento lateral del lóbulo medio (imagen 85), el cual mide 5 mm, sin cambios en su tamaño. No han aparecido otros nuevos nódulos en el parénquima pulmonar. Corazón de tamaño normal. Pleura y pericardio sin alteraciones. Grandes vasos mediastínicos de trayecto y calibre conservado. Ateromatosis aórtica. No se observan linfonodos mediastínicos mayores a 10 mm. No se observan lesiones óseas traumáticas ni destructivas en el esqueleto óseo torácico.

Impresión diagnóstica:
Nódulo pulmonar en lóbulo medio, sin cambios respecto a estudio disponible de Mayo del 2016.